Descripción de hallazgos:
Traquea y bronquios principales permeables. Extenso enfisema centrolobulillar y paraseptal bilateral, de predominio en lóbulos superiores Opacidades en segmento apical del lóbulo superior derecho, apico posterior del lóbulo superior izquierdo de aspecto cicatricial. En el segmento lingular superior ha disminuido de tamaño e foco de condensación descrito en examen previo. Nódulos pulmonares menores a 5 mm, sin cambios, Derrame pleural leve bilateral, sin cambios. Grandes vasos mediastínicos de calibre y trayecto normales. No se observa linfonodos mediastínicos aumentados de tamaño. Corazón de tamaño normal. Adenopatías hiliares bilaterales. Reservorio de quimioterapia con catéter con extremo distal en vena cava superior.

Impresión:
Disminución de tamaño del foco de condensación en lingula. Leve derrrame pleural bilateral mayor a izquierda, sin variaciones. Resto sin cambios significativos.